TOMOGRAFÍA COMPUTADA DE TÓRAX

HALLAZGOS:
Examen técnicamente adecuado, con buena opacificación de la arteria pulmonar y sus ramas. No se observan defectos de llene en el árbol arterial pulmonar compatibles con trombos. Tronco de la arteria pulmonar de 29 mm de diámetro. Cámaras cardiacas de tamaño conservado, con relación VD/VI < 1. Grandes vasos mediastínicos de calibre conservado. Placas de ateroma parcialmente calcificadas aórto-coronarias y de vasos supraaórticos. Adenopatía subcarinal aislada de hasta 14 mm. Pericardio sin alteraciones. Derrame pleural bilateral leve, mayor a izquierda. Árbol traqueo-bronquial principal permeable. Pulmón izquierdo hipoinsuflado, con elevación del hemidiafragma. Atelectasias subsegmentarias en lóbulo medio, língula y basales izquierdas. No se observan imágenes de condensación. Discreto patrón en mosaico difuso Nódulo en vidrio esmeri de 8 mm en el segmento superior del lóbulo inferior derecho (imagen 128). Esqueleto torácico sin lesiones traumáticas ni infiltrativas evidentes. Incurvación cifo-escoliótica de convexidad derecha de la columna dorsal, asociado a cambios degenerativos. Incidentalmente se observa un pequeño quiste hepático de 8 mm en el segmento caudado.

IMPRESIÓN:
Examen sin evidencias de tromboembolismo pulmonar. Ateromatosis aorto-coronaria y de vasos supraaórticos. Leve derrame pleural bilateral mayor a izquierda. Nódulo pulmonar subsólido en el lóbulo inferior derecho, de aspecto indeterminado. Leve patrón en mosaico difuso, que puede estar en contexto de patología de la vía aérea pequeña. Adenopatía mediastínica aislada. Atelectasias subsegmentarias bilaterales.